TC de tórax
Hallazgos: Árbol traqueo-bronquial principal permeable. Pulmones sin imágenes de condensación, no se observan nódulos sospechosos. Nódulo de 3 mm en lóbulo inferior izquierdo adyacente a un vaso (imagen 208), con características de posible linfonodo y que no ha variado. Superficies pleurales y pericardio sin alteraciones. Corazón de tamaño normal. Grandes vasos mediastínicos de trayecto y calibre normal. No se observa linfonodos mediastínicos mayores de 10 mm. Espondilosis dorsal. Esqueleto torácico sin lesiones traumáticas ni infiltrativas.
Impresión diagnóstica: Examen sin evidencia de diseminación al tórax.